TC de tórax

Hallazgos:
Examen limitado por artefacto de movimiento. Árbol tráqueo-bronquial principal permeable. Grandes vasos mediastínicos de trayecto y calibre normal. Pulmones bien insuflados, áreas de enfisema centro-acinar de predominio en lóbulos superiores. Patrón nodular de distribución centrolobulillar, de predominio basal posterior de ambos pulmones, con áreas de árbol en brote bilateral, engrosamiento de la pared de algunos bronquiolos y algunos focos de condensación lobulillar.. Nódulos de aspecto inespecífico en ambos pulmones, que miden hasta 7 mm de diámetro máximo. No se observa derrame pleural. No se observa linfonodos mediastínicos aumentados de tamaño. Algunos linfonodos cervicales y paraespfágicos que miden hasta 8 mm. Corazón de tamaño normal. Engrosamiento esofágico difuso.

Impresión diagnóstica:
Patrón nodular centrolobulillar con zonas de arbol en brote, compatible con bronquiolitis infecciosa. Enfisema pulmonar. Pequeños nódulos pulmonares de aspecto inespecífico. Signos de esofagitis, considerar candidiasis esofágica.